TC de tórax

Antecedentes clínicos:
Adenocarcinoma pulmonar. Control. Se compara con tomografía del 2 de agosto de 2018.

Hallazgos:
Tráquea y bronquios permeables. Persisten las opacidades nodulares pulmonares bilaterales de similar morfología y tamaño que en el estudio previo. Persiste la imagen de atelectasia derecha con dilatación bronquial. No han aparecido lesiones nodulares en relación a esta alteración No han aparecido focos de condensación u otros nódulos pulmonares. Superficies pleurales normales. Corazón y grandes vasos sin cambios. Aterosclerosis aórtica y de arterias coronarias. No se observan adenopatías hiliares o mediastínicas. Estructura ósea sin lesiones destructivas o infiltrativas.

Impresión:
Examen sin cambios al comparar con estudio previo.